Tomografía computada de tórax
Descripción de hallazgos: Vía aérea principal permeable. No se identifican focos de consolidación ni nódulos sospechosos. No se observa derrame pleural ni pericárdico. Grandes vasos mediastínicos de trayecto y calibre normal. Corazón de tamaño normal. No se identifican adenopatías mediastínicas ni hiliares. Pequeña hernia hiatal. No se observan lesiones óseas traumáticas ni destructivas en el esqueleto torácico.
Impresión: Sin hallazgos de diseminación a nivel torácico.